TC DE TÓRAX
HALLAZGOS: Examen técnicamente adecuado, con buena opacificación de la arteria pulmonar y sus ramas. No se observan defectos de llene en el árbol arterial pulmonar compatibles con trombos. Tronco de la arteria pulmonar de 30 mm de diámetro. Cámaras cardiacas de tamaño conservado, con relación VD/VI < 1. Grandes vasos mediastínicos sin alteraciones. No se observan linfonodos mediastínicos aumentados de tamaño. Superficies pleurales y pericardio sin alteraciones. Árbol traqueo-bronquial principal permeable, con algunas bronquiectasias cilíndricas y en lóbulo medio y en la língula, ya visibles en estudio del 2017. Pulmones adecuadamente insuflados, sin imágenes de condensación. Nódulos pulmonares sólidos de 4 mm en el segmento lateral del lóbulo medio (imágenes 177 y 198). Nódulo pulmonar sólido de 3 mm en el segmento basal lateral del lóbulo inferior derecho (imagen 179). Nódulo pulmonar sólido de 12 mm en el segmento anterior del LSI. Atelectasias subsegmentaria en língula y lóbulo medio. Esqueleto torácico sin lesiones.
IMPRESIÓN DIAGNÓSTICA: Examen sin evidencias de tromboembolismo pulmonar. Leve dilatación del tronco de la arteria pulmonar. Nódulo pulmonar sólido izquierdo, se sugiere control con TC en 3 meses. Bronquiectasias cilíndricas bilaterales.